DESCRIPCIÓN DE HALLAZGOS: Examen pulmonar limitado por artefacto de movimiento respiratorio. Árbol traqueo-bronquial principal es permeable. Condensación atelectásica del lóbulo inferior derecho, atelectasia pasiva parcial y pequeños focos de consolidación del lóbulo inferior izquierdo. Leve derrame pleural bilateral, mayor a derecha. Leve derrame pericárdico. Corazón de tamaño aumentado. Dispositivo tipo DAI sobreproyectado en hemitórax izquierdo, con electrodos en aurícula derecha y ambos ventrículos. Tronco de la arteria pulmonar mide 30 mm. Grandes vasos de trayecto y calibre normales. Ateromatosis cálcica aórtica y de vasos supraaórticos. Adenopatías mediastínicas paratraqueales inferiores derechas de hasta 15 mm. Esqueleto torácico sin lesiones traumáticas ni destructivas.
IMPRESIÓN: Condensación del lóbulo inferior derecho y pequeños focos en lóbulo inferior izquierdo. Leve derrame pleural bilateral, mayor a derecha. Cardiomegalia. Leve derrame pericárdico. Ateromatosis cálcica aórtica y vasos supraaórticos.